TC de tórax
Hallazgos: Examen técnicamente adecuado, con buena opacificación de la arteria pulmonar y sus ramas. No se observan defectos de llene endovasculares en el árbol arterial pulmonar compatibles con trombos. Tronco de la arteria pulmonar de 30 mm de diámetro. Relación VD/VI < 1. Grandes vasos mediastínicos sin alteraciones. Cardiomegalia Derrame pleural bilateral moderado asociado a atelectasias pasivas bibasales. Árbol traqueo-bronquial principal permeable. Pulmones adecuadamente insuflados, sin imágenes de condensación. Bandas parenquimatosas lineales bilaterales. Esqueleto torácico sin lesiones. Algunos linfonodos aumentados de tamaño hasta 12mm en su eje menor.
Impresión: Examen sin evidencias de tromboembolismo pulmonar. Cardiomegalia. Derrame pleural asociado a atelectasias bilaterales. Adenopatías mediastínicas.